Informe de TC de tórax
Descripción de hallazgos: Se logra adecuada opacificación de arteria pulmonar y sus ramas segmentarias. No se observan defectos de llene sugerentes de trombos. Arteria pulmonar a nivel de la bifurcación de calibre normal (25 mm). Cámaras cardiacas de tamaño normal, con relación VD/VI menor a 1, sin desviación septal. Grandes vasos mediastínicos de trayecto y calibre normal. Árbol tráqueo-bronquial principal permeable. Pulmones regularmente insuflados, sin imágenes de condensación. Se identifica derrame pleural bilateral de leve cuantía, de predominio derecha. Atelectasias pasivas subsegmentarias bibasales. No se observa linfonodos mediastínicos mayores de 10 mm.
Impresión: Examen negativo para tromboembolismo pulmonar. Leve derrame pleural bilateral con atelectasias subsegmentarias bibasales.